Tomografía computada de tórax

Descripción de hallazgos:
Examen técnicamente limitado por artefacto de movimiento. Árbol traqueo-bronquial principal permeable, con engrosamiento de las paredes y bronquiectasias cilíndricas y bronquiolectasias bilaterales. Respecto a estudio previo persiste sin mayores cambios la alteración de la arquitectura pulmonar, caracterizada fundamentalmente por aumento de la densidad del parénquima en vidrio esmerilado, y escasas áreas reticulares con bronquiectasias por tracción sin panal. Leve enfisema paraseptal en lóbulos superiores. No se observa opacidades pulmonares nuevas. Derrame pleural bilateral de leve menor cuantía que en estudio previo. Pericardio sin alteraciones. Corazón de tamaño aumentado. No se observa derrame pericárdico. Calcificaciones parietales aórticas de predominio en el arco. Tronco de la arteria pulmonar mide 29 mm. Resto de vasos mediastínicos de trayecto y calibre normales. Actualmente no se observa neumomediastino. Ateromatosis calcificada de vasos supraaorticos. Han disminuido de tamaño las adenopatías paratraqueales bilaterales. Linfonodo subcarinal calcificado. Esqueleto torácico sin lesiones traumáticas ni infiltrativas evidentes.

Impresión:
Alteración pulmonar difusa con vidrio esmerilado como elemento predominante, y escasos elementos de fibrosis, sin variaciones significativas. No se observa neumomediastino ni neumotórax derecho en este examen. Derrame pleural bilateral, de leve menor cuantía. Cardiomegalia y signos de hipertensión pulmonar.